TC DE TÓRAX

HALLAZGOS:
Árbol traqueobronquial principal permeable. Pulmones adecuadamente insuflados. No se observa foco de condensación. Extensa distorsión de la arquitectura del parénquima pulmonar, caracterizada por extensas áreas de panalización, bronquiectasias y bronquiolectasias por tracción bilaterales periféricas, mayores en las bases y en el pulmón derecho. También se observa algunos quistes pulmonares bilaterales y opacidades reticulares principalmente en el pulmón izquierdo. Mínimo enfisema paraseptal. No se observa nódulos sospechosos. Superficie pleural y pericárdica sin alteraciones. Corazón de tamaño normal. Grandes vasos mediastínicos de trayecto y calibre conservados. El tronco de la arteria pulmonar mide 26 mm. Ateromatosis cálcica de vasos supraaórticos, aorta y arterias coronaria. Adenopatías mediastínicas calcificadas, la mayor de ellas de 14 mm paratraqueal inferior derecho. Adenopatía paratraqueal inferior izquierda de 15 mm. Nódulo tiroideo izquierdo, de igual tamaño que estudio anterior. No se observa lesiones óseas de aspecto traumático ni sustitutivo.

IMPRESIÓN:
Enfermedad pulmonar difusa con extensa fibrosis, patrón compatible con UIP. Ateromatosis cálcica de vasos supraaórticos, aorta y coronarias. Adenopatías mediastínicas. Nódulo tiroideo izquierdo, sin cambios de tamaño.